Hallazgos: Tráquea y bronquios de calibre normal, permeables. Algunas bronquiectasias cilíndricas en lóbulo medio, língula y lóbulos inferiores. No se identifica nódulos pulmonares sospechosos ni áreas de condensación. Bandas atelectásicas en lóbulo medio y língula. No se identifica derrame pleural. Corazón de tamaño normal. No hay evidencias de derrame pericárdico. Arteria pulmonar de calibre normal. Aorta de calibre y trayecto normales. No se identifica adenopatías mediastínicas ni axilares. No se identifica lesiones óseas.
Impresión diagnóstica: Escasas bronquiectasias cilíndricas bilaterales.